Tomografía computada de tórax
Hallazgos: Árbol traqueo bronquial principal permeable. Traqueostomía permeable. Se observa dos masas pulmonares hipodensas y con calcificaciones amorfas centrales, una en el segmento ápico posterior del lóbulo superior izquierdo, bien delimitada, de base pleural, que mide 3.2 x 2.6 x 3.3 cm, y que infiltra la pared torácica erosionando el arco anterior de la primera costilla. La otra masa se ubica en el segmento anterior del lóbulo superior derecho periférica, mide 5.9 x 5.6 x 5 cm, infiltra la pared torácica, erosionando arco anterior de la tercera costilla. Nódulo de 6 mm subpleural en segmento basal medial del lóbulo inferior derecho. No se observan adenopatías mediastínicas. Aorta torácica y arteria pulmonar, de trayecto y calibre conservado. Se observan placas de ateroma calcificadas en aorta torácica. Calcificaciones coronarias. Corazón de tamaño conservado. No se observa derrame pleural ni derrame pericárdico. No se observa neumotórax. Esófago torácico difusamente dilatado.
Impresión: Masas pulmonares bilaterales de aspecto neoplásico, infiltran la pared torácica. Pequeño nódulo pulmonar de LID.